Informe de TC de tórax

Hallazgos:
Árbol tráqueo-bronquial principal permeable. Grandes vasos mediastínicos de trayecto y calibre normal. Pulmones bien insuflados, sin sombras de condensación. Nódulo pulmonar de 2 mm completamente calcificado en el segmento apical del lóbulo superior derecho, de aspecto no agresivo. Nódulo pulmonar de 3 mm en el segmento superior del lóbulo inferior derecho. Nódulo de 2 mm en la língula. No se observa derrame pleural. No se observa linfonodos mediastínicos aumentados de tamaño. Corazón de tamaño normal. Ateromatosis aórtica.

Impresión diagnóstica:
Nódulos pulmonares bilaterales de naturaleza indeterminada. Ateromatosis aórtica.